INFORME DE TC DE TÓRAX

HALLAZGOS:
Vía aérea principal permeable. No se observa focos de condensación. Atelectasias bibasales, mayor a derecha. No se observa nódulos pulmonares sospechosos. Bula apical derecha de 33 mm, con pequeñas calcificaciones en la periferia. No se observa derrame pleural. La arteria pulmonar principal mide 30 mm. Calcificaciones parietales aórticas. Corazón de tamaño conservado. Calcificaciones en el anillo mitral y plano valvular aórtico. No se observa derrame pericárdico. Linfonodos mediastínicos de tamaño normal. Calcificaciones esplénicas, posiblemente granulomas. Secuelas de fracturas costales bilaterales y acentuados cambios degenerativos en columna dorsal, con hipercifosis y múltiples acuñamientos dorsales medios. Aparente secuela de fractura del cuerpo del esternón.

IMPRESIÓN DIAGNÓSTICA:
Atelectasias bibasales, mayor a derecha. Ateromatosis aórtica.